Tomografía computada de tórax

Hallazgos:
Se logra adecuado contraste a nivel de arteria pulmonar y ramas segmentarias. Se observa defecto de llene compatible con trombo en rama para el segmento basal posterior derecho. Resto de las arterias visibles permeables Arteria pulmonar a nivel de la bifurcación de calibre normal. Cámaras cardiacas de tamaño normal, sin desviación de septo y con relación VD/VI menor a 1. Árbol tráqueo-bronquial principal permeable. Grandes vasos mediastínicos de trayecto y calibre normal. Pulmones sin imágenes de condensación. Atelectasias basales bilaterales. Nodulo en segemnto anterior del LSI calciicado de 10 mm. Pequeño nódulo de 5 mm subpleural en segemento lateral del medio y otro de 6 mm en segemnto anterio del lóbulo superior derecho. Derrame pleural bilateral de leve cuantía. No se observa linfonodos mediastínicos aumentados de tamaño.

Impresión:
Tromboemblismo pulmonar segmentaria basal derecho. Derrame pleural bilateral. Nódulos pulmonares de naturaleza indeterminada.